HALLAZGOS: Aorta torácica de calibre y trayecto conservados en todos sus segmentos. No se observan flaps de disección, uceras penetrantes ni hematomas intramurales. Las aorta ascendente mide 22 mm y el tronco de la arteria pulmonar 19 mm. Árbol traqueo-bronquial principal permeable. Pulmones adecuadamente insuflados, sin imágenes de condensación ni nódulos. Superficies pleurales y pericardio sin alteraciones. Corazón de tamaño normal. Grandes vasos mediastínicos de trayecto y calibre normales. No se observan linfonodos mediastínicos aumentados de tamaño. Esqueleto torácico sin lesiones traumáticas ni infiltrativas evidentes. En forma incidental se observa contenido denso vesicular, sugerente de colelitiasis.
IMPRESIÓN: Colelitiasis. Resto del examen sin hallazos significativos.